Informe de TC de tórax
Descripción de hallazgos: Vía aérea principal permeable. Fenómenos de impactación mucosa de la vía aérea distal en lóbulos inferiores. No se observa focos de condensación. Opacidades de aspecto atelectásico en el lóbulo medio. No se observa derrame pleural. Grandes vasos mediastínicos de calibre normal. Calcificaciones parietales aórticas y de troncos supraaórticos. Corazón de tamaño normal. No se observa derrame pericárdico. Calcificaciones en arterias coronarias. Linfonodos mediastínicos de tamaño normal. Esqueleto torácico sin lesiones destructivas. Secuelas de fracturas costales derechas.
Impresión: Ateromatosis aortocoronaria y de troncos supraaórticos.